Informe de TC de tórax

Hallazgos:
Tráquea y bronquios principales permeables. Densidades lineales irregulares en el vértice de los lóbulos superiores, asociadas a bronquiectasias y bronquiectasia por tracción posiblemente secuelares actínicas, sin cambios. Tenue opacidad en vidrio esmerilado en el segmento superior del lóbulo inferior izquierdo, estable (imagen 123). Ha aparecido foco de relleno alveolar nodular de 11 mm en el segmento medial del lóbulo medio (imagen 220) y pequeño nódulo de 4 mm en el mismo segmento (imagen 185), no evidentes en estudio previo. Se han resuelto opacidades en vidrio esmerilado en ambos lóbulos inferiores, escasas opacidades residuales del lóbulo inferior izquierdo. Banda atelectásica basal izquierda. Superficies pleurales y pericardio sin alteraciones. Corazón de tamaño normal. Grandes vasos mediastínicos calibre y trayecto habituales. Ateromatosis aortocoronaria. No se observa linfonodos mediastínicos aumentados de tamaño. No se identifica lesiones óseas destructivas ni infiltrativas.

Impresión:
Cambios actínicos en lóbulos superiores, estables. Foco de relleno alveolar nodular y pequeño nódulo en lóbulo medio, el aspecto y la evolución sugieren que son de naturaleza inflamatoria infecciosa. Resolución de focos inflamatorios en ambos lóbulos inferiores. Resto sin variación.